Informe de TC de tórax
Hallazgos: Árbol tráqueo-bronquial principal permeable. Grandes vasos mediastínicos de trayecto y calibre normal. Pulmones bien insuflados, sin imágenes de condensación. Pequeño nódulo de ubicación subpleural en la cisura menor de 4 mm. (imagen 95) No se observa derrame pleural. No se observa linfonodos mediastínicos aumentados de tamaño. Corazón de tamaño normal.
Impresión: Pequeño nódulo pulmonar derecho de naturaleza indeterminada.